TC de tórax

Hallazgos:
Como hallazgo principal del estudio se ha encontrado una lesión ovalada bien delimitada con densidad espontánea de 30 UH, que no realza en forma significativa tras la administración de contraste endovenoso, ubicada a nivel de la ventana aortopulmonar, sin infiltrar las estructuras adyacentes, mide 30 mm y se encuentra en continuidad anatómica con la imagen correspondiente al nervio vago izquierdo, en este mismo trayecto existe una segunda lesión fusiforme en la región supra aórtica, de menor tamaño (10 mm) pero similares características de densidad. No se encontró otras lesiones expansivas intratorácicas, en la pared torácica derecha, profundo al músculo serrato a nivel de la línea axilar anterior a la altura de la sexta costilla existe una lesión ovalada intramuscular de aproximadamente 27 mm, de baja densidad (20 UH). Tráquea y bronquios principales permeables, pulmones expandidos, presentando pequeñas opacidades nodulares, no hay focos de condensación. No hay derrame pleural ni pericárdico. Las imágenes del abdomen superior muestran pequeñas imágenes de aspecto quísticas en el hígado.

Impresión diagnóstica:
Lesiones expansivas de aspecto no agresivo sugerente de neurofibromas en la región supra aórtica y ventana aortopulmonar, que probablemente correspondan a neurofibromas del nervio vago. Lesión intramuscular de la pared torácica derecha, también probablemente un neurofibroma.